Tomografía computada de tórax
Hallazgos: Tráquea y bronquios principales permeables. Tubo traqueal a 30 mm de la carina. Secreciones en el lumen de la tráquea y bronquios principales. Atelectasia de los segmentos basales de los lóbulos inferiores. Nódulo de 7 mm en vidrio esmerilado del segmento lateral del lóbulo medio. No se identifica focos de condensación. Leve a moderado derrame pleural bilateral, con componente intracisural a izquierda, sin signos de loculación. Neumotórax bilateral laminar en contexto postquirúrgico. Tubos pleurales (2) de inserción subxifoidea, con extremo distal en region anterosuperior de cada espacio pleural. Otros dos tubos de drenaje también de inserción subxifoidea con extremos distales en el mediastino, adyacentes a la aurícula derecha y en plano aorto-pulmonar. Corazón de tamaño normal. Escasa cantidad líquido pericárdico. Calcificaciones en el plano valvular aórtico. Prótesis de aorta ascendente desde la unión sinotubular hasta el inicio del arco aórtico. Desde este punto se observa flap de disección que se extiende a vasos supraaórticos proximales con lumen falso trombosado en carótida y subclavia izquierdas, permeables hacia distal. El flap se extiende a nivel del istmo aórtico. El origen de las arterias coronarias impresiona permeable. Neumomediastino leve, con aumento de densidad del tejido adiposo mediastínico, sin lograr delimitar una colección. Linfonodos paratraqueales inferiores derechos aumentados de tamaño, hasta 18 mm. Enfisema de partes blandas cervical inferior y pectoral escaso. Esqueleto torácico sin lesiones óseas de aspecto agresivo. Alambres de esternotomía bien alineados. No se observa dehiscencia esternal ni focos de osteólisis. Sonda enteral con extremo distal infradiafragmático. Catéteres venosos centrales yugulares derechos con extremos distales en vena cava superior. Aumento difuso de tamaño de la glándula tiroides.
Impresión diagnóstica: Cambios de aspecto postquirúrgico mediastínicos. No se observa colecciones. Atelectasias de lóbulos inferiores. Derrame pleural bilateral. Adenopatía paratraqueal derecha.